Tomografía computada de tórax

Hallazgos:
Árbol traqueo-bronquial principal permeable. Engrosamiento bronquial en lóbulo inferior derecho. No se observa imágenes de condensación ni nódulos pulmonares sospechosos. Imagen de consolidación de aspecto atelectásico del segmento basal posterior del lóbulo inferior derecho. Leve derrame pleural bilateral mayor a derecha y a izquierda laminar. Corazón de tamaño normal, Pericardio sin alteraciones. Calcificaciones coronarias. Grandes vasos mediastínicos de calibre conservado. Defecto de llene de la vena yugular interna derecha, pudieran ser reciente. Dilatación de la vena ácigos y varices periesofágicas. No se observan adenopatías mediastínicas, hiliares ni axilares. Esqueleto torácico sin lesiones traumáticas ni infiltrativas evidentes. Espondilosis dorsal. Imagen esclerótica en un cuerpo vertebral dorsal bajo, con aspecto de un foco de enostosis

Impresión:
Leve derrame pleural bilateral, con atelectasia pasiva del lóbulo inferior derecho. Signos de trombosis de la vena yugular derecha. Ateromatosis coronaria.